Informe de TC de tórax
Descripción de hallazgos: Árbol tráqueo-bronquial principal permeable. Hidroneumotórax moderado izquierdo con un tubo pleural que ingresa por el flanco con su extremo en el tercio superior del hemitórax. Se observa un moderado engrosamiento con densidad de partes blandas en el hemidiafragma izquierdo que se extiende por la superficie diafragmática y la pared torácica en forma concéntrica y compromete la musculatura de la pared toráco-abdominal ipsilateral. Opacidades en vidrio esmerilado izquierdas de predominio en el lóbulo inferior. Nódulo cisural, poligonal, de 6 mm en el lóbulo medio (imagen 89 de 191), no se observan otros nódulos mayores a 4mm. Pericardio con engrosamiento en la región inferior. Corazón de tamaño normal. Grandes vasos mediastínicos de trayecto y calibre normal. No se observan linfonodos mediastínicos aumentados de tamaño. Esqueleto torácico sin lesiones. Enfisema de partes blandas torácico-izquierda.
Impresión: Moderado engrosamiento de la superficie pleural en el hemidiafragma izquierdo que se extiende a la pared toráco-abdominal ipsilateral, compatible con compromiso neoplásico, posiblemente un mesotelioma. Moderado hidroneumotórax izquierdo. Enfisema de partes blandas torácico izquierdo.